INFORME DE TC DE TÓRAX
DESCRIPCIÓN DE HALLAZGOS: Examen técnicamente adecuado, con adecuada opacificación de la arteria pulmonar y sus ramas. Se observan defectos de llene lineales a nivel de ramas segmentarias para los lóbulos superior e inferior izquierdo, a nivel de ramas segmentarias para lóbulo superior derecho y ramas segmentarias y subsegmentarias del lóbulo inferior derecho. Arteria pulmonar mide 28 mm. Aumento de tamaño de cámaras cardíacas derechas, con relación VD/VI mayor de 1. Dilatación de arteria bronquial derecha que se origina de la aorta descendente a nivel del cuerpo vertebral D6. Árbol traqueo bronquial principal permeable. Nódulo calcificado de 3 mm en segmento lateral del LM, benigno. No se observan nódulos sospechosos. No se observa derrame pleural ni pericárdico. Resto de grandes vasos mediastínicos de calibre y trayecto normales. Ateromatosis cálcica aórtica y de vasos supraaórticos Linfonodos mediastínicos de tamaño normal. Esqueleto torácico sin lesiones infiltrativas.
IMPRESIÓN: Hallazgos compatibles con tromboembolismo pulmonar. Cardiomegalia con aumento de tamaño de cámaras derechas. Dilatación de arteria bronquial derecha. Ateromatosis aórtica y de vasos supraaórticos.